Tomografía computada de tórax
Descripción de hallazgos: Árbol tráqueo-bronquial principal permeable. Ha aparecido un foco de condensación lingular, marginado por vidrio esmerilado y ha aumentado en extensión el foco de condensación del segmento basal anteromedial del LII. Estabilidad de los focos de condensación conocidos del lóbulo medio, de los segmentos basales posterior y lateral del lóbulo inferior derecho. Han aparecido pequeños nódulos subpleurales de hasta 6 mm en los segmentos anterior y posterior del lóbulo superior derecho y adyacentes al foco de condensación lingular descrito. El resto de los nódulos pulmonares conocidos no presentan variaciones significativas. Leve derrame pleural izquierdo y mínimo derrame pericárdico, de similares cuantías. Grandes vasos mediastínicos de trayecto y calibre normales. Catéter venoso central izquierdo sin cambios de posición. No se observan linfonodos mediastínicos aumentados de tamaño. Leve disminución de altura del cuerpo vertebral T4, sin cambios. El resto del examen no ofrece nuevos hallazgos de relevancia que consignar.
Impresión diagnóstica: Progresión del compromiso pulmonar bilateral, con aparición de un nuevo foco de condensación lingular y de nódulos pulmonares bilaterales.